TC DE TÓRAX

DESCRIPCIÓN DE HALLAZGOS:
Vía aérea principal permeable. No se observan imágenes de condensación. Pequeños nódulos calcificados apicales pulmonares, apicales derecho, benignos. Persisten algunos nódulos pulmonares bilaterales, el mayor de 10 mm subpleural en el segmento basal lateral del lóbulo inferior derecho, que no han variado de tamaño respecto a examen previo. no se observa derrame pleural ni neumotórax. Grandes vasos mediastínicos de calibre conservado. Como variante anatómica, la arteria vertebral izquierda se origina el arco aórtico. Corazón de tamaño normal. Linfonodos prevasculares y paracardíacos derechos de hasta 11 mm, sin variaciones significativas respecto a examen previo.

IMPRESIÓN:
Nódulos pulmonares bilaterales de naturaleza indeterminada, estables en tamaño. Adenopatías prevasculares y paracardiacas derechas sin cambios.